Informe de TC de tórax
Hallazgos: Tráquea y bronquios principales permeables. Fina cicatriz retráctil del vértice pulmonar derecho con enfisema adyacente. Mínimo enfisema paraseptal en ambos vértices pulmonares. Pequeño foco de fibrosis cortical posicional del lóbulo inferior derecho en relación a osteofitos vertebrales. Nódulo pulmonar sub sólido de 3 mm en lóbulo superior izquierdo (imagen 45). Aorta torácica, troncos supraaórticos de calibre conservado, presenta leve calcificación parietal. Corazón de tamaño conservado. No se demostró adenopatías mediastínicas, hiliares, ni supraclaviculares. Superficies pleurales normales, sin derrame pleural.
Impresión: Mínimo enfisema. Cicatriz pulmonar parenquimatosa del lóbulo superior derecho. Discreta ateromatosis aórtica. Pequeño nódulo pulmonar indeterminado.